TC de tórax

Hallazgos:
Adecuado contraste de la arteria pulmonar y sus ramas, no se observa defectos de llenado compatibles con trombos. El tronco arterial pulmonar mide 30 mm. Corazón con leve dilatación del VI. Aorta permeable de calibre normal, vasos supraaórticos permeables. Leve dilatación de arterias bronquiales. No se observa derrame pericárdico. Leve derrame pleural izquierdo. Vía aérea principal permeable. Algunas bronquiectasias cilíndricas en los segmentos basales del lóbulo inferior izquierdo. Atelectasia central en el mismo lóbulo. Banda parenquimatosa retráctil en el segmento posterior del lóbulo superior derecho. Se han resuelto casi completamente los focos de condensación y nódulos centrolobulillares descritos en exámenes previos, quedando un tenue vidrio esmerilado difuso bilateral. Imágenes quísticas aéreas de pared fina en el segmento superior del lóbulo inferior izquierdo y en lóbulos superiores, compatibles con neumatoceles. No se observa neumotórax. Sin lesiones óseas de carácter agresivo. Catéter central periférico izquierdo con extremo en vena cava superior. Algunos linfonodos cervicales inferiores izquierdos, axilares, hiliares y mediastínicos levemente aumentados de tamaño.

Impresión diagnóstica:
Sin evidencia de tromboembolismo pulmonar. Resolución significativa del compromiso infeccioso pulmonar bilateral. Leve derrame pleural izquierdo. Pequeñas adenopatías axilares, hiliares y mediastínicas. Leve dilatación del VI. Resto sin cambios significativos.